TC de tórax

Descripción de hallazgos:
Árbol tráqueo-bronquial principal permeable. Engrosamiento bronquial y bronquiolar bilateral asociado a opacidades nodulares con morfología de árbol en brote más evidente en el LSD. Impactación mucosa de la vía aérea en la língula. Escasos focos de vidrio esmerilado bilateral. No se observan focos de condensación. Pequeños quistes pulmonares sin cambios. No se observa derrame pleural. Grandes vasos mediastínicos de trayecto y calibre normal. Calcificación en pared lateral de arco aórtico Corazón de tamaño normal. No se observa linfonodos mediastínicos aumentados de tamaño. Pectus excavatum.

Impresión:
Pequeños quistes pulmonares sin variaciones. Signos de bronquiolitis infecciosa leve.